TOMOGRAFÍA COMPUTADA DE TÓRAX
HALLAZGOS: Árbol tráqueo-bronquial principal permeable. Ascenso del hemidiafragma derecho. Al comparar con estudios anteriores persisten signos enfermedad pulmonar intersticial caracterizado por vidrio esmerilado y retículo central y periférico, asociado bronquiectasias por tracción. En las regiones apicales y en ambas bases se observan quistes subpleurales, que no presenta cambios significativos. Se observa aumento de las opacidades en vidrio esmerilado en ambas regiones inferiores, de distribución peribroncovascular y periférica. No se observan focos de condensación o nódulos. Cambios quirúrgicos en el hemitórax derecho. No se observa derrame pleural ni neumotórax Corazón de tamaño normal. Pericardio sin alteraciones. Grandes vasos mediastínicos de trayecto y calibre normales. Linfonodos mediastínicos de tamaño normal. Esqueleto torácico sin lesiones traumáticas ni destructivas.
IMPRESIÓN: Enfermedad intersticial difusa con elementos de fibrosis y patrón inconsistente con UIP, con aumento de las áreas de vidrio esmerilado que pueden estar en contexto de progresión de su enfermedad. Un compromiso infeccioso parece menos probable.